TOMOGRAFÍA COMPUTADA DE TÓRAX
HALLAZGOS: Examen técnicamente adecuado, con buena opacificación de la arteria pulmonar y sus ramas. Artefactuado por movimiento respiratorio, lo que dificulta la evaluación de las ramas subsegmentarias pulmonares. No se observan defectos de llene en el árbol arterial pulmonar compatibles con trombos. Tronco de la arteria pulmonar de 24 mm de diámetro. Corazón de tamaño aumentado en forma global, con relación VD/VI < 1. Calcificación de arterias coronarias. Grandes vasos mediastínicos sin alteraciones. Placas de ateroma calcificadas en aorta y en origen de vasos supraaórticos. Linfonodos paratraqueales inferiores derecho e izquierdos y subcarinales aumentados de tamaño, miden hasta 12 mm. No se observa derrame pericárdico. Derrame pleural bilateral de leve cuantía. Árbol traqueo-bronquial principal permeable. Pulmones poco insuflados, con engrosamiento septal asociadas a algunos focos de vidrio esmerilado en zonas de declive de segmentos basales de ambos campos pulmonares y en segmento apico-posterior de LSI. Dos nódulos sólidos de 7 mm en segmentos lateral de LSD (imagen 150) y medial de LM (imagen 132). Esqueleto torácico sin lesiones. Marcapasos en región pectoral izquierda, con electrodos en aurícula y ventrículo derechos.
IMPRESIÓN: Examen sin evidencias de tromboembolismo pulmonar. Signos de edema pulmonar. Cardiomegalia global. Nódulos pulmonares derechos de naturaleza indeterminada. Adenopatías mediastínicas. Ateromatosis aorto- coronaria y vasos supraaórticos.